Tomografía computada de tórax
Hallazgos: Árbol traqueo bronquial principal permeable. Los nodulos pulmonares preexistentes no han variado de tamaño. Se observa aparición de nuevos nódulos Nódulo de 6 mm en segmento superior del lóbulo inferior derecho. Nódulo de 9 mm en segmento superior del lóbulo inferior derecho. Nódulo de 6 mm en el segmento superior del lóbulo inferior derecho. Nódulo de 7 mm en segmento basal posterior del lóbulo inferior derecho. Nódulo de 2 mm en segmento basal lateral del lóbulo inferior derecho. Conglomerado de nódulos peribronquiales que en su conjunto miden 49 mm en el segmento lingular superior del lóbulo superior izquierdo, con nódulo satélite de 11 mm. Nódulo de 2 mm subpleural en el segmento lingular superior del lóbulo superior izuquierdo. No se observan adenopatías mediastínicas. Grandes vasos mediastínicos de calibre consdervado, permeables. Corazón de tamaño normal. No se observa derrame pleural ni neumotórax.
Impresión: Signos de progresión de la enfermedd metastásica, con aparición de numerosos nódulos pulmonares bilaterales.